TC de tórax

Hallazgos:
Cáncer de ovario, se compara con exámenes previos, último de julio de 2019. Hallazgos. Vía aérea principal permeable. No se observa condensaciones ni nódulos de carácter sospechoso. Pequeño nódulo calcificado en el lóbulo medio, benigno. No se observó derrame pleural. Reservorio de quimioterapia pectoral derecho con extremo de catéter en vena cava superior. Grandes vasos mediastínicos permeables y de calibre normal. Corazón de tamaño normal, no se observa derrame pericárdico. No se identificaron adenopatías ni lesiones óseas.

Impresión:
Sin evidencia de diseminación torácica.